Informe de TC de tórax
Hallazgos: Árbol traqueo bronquial principal permeable. No se identifican imágenes de condensación Imagen lineal en segmento medial del lóbulo medio, que retrae el parénquima adyacente, de aspecto residual. Dos nódulos sólidos de 3 mm, en el segmento anterior del lóbulo superior derecho, ( img 47 y 62).} y uno adosado a la superficie pleural con aspecto de linfonodo intrapulmonar (img 63). Nódulo de 3 mm en el segmento apicoposterior del LSI (imagen 23). Superficies pleurales y pericardio sin alteraciones. Corazón de tamaño normal. Ateromatosis de arterias coronarias. Grandes vasos mediastínicos de trayecto y calibre normales. Calcificaciones parietales aórticas. No se identifican linfonodos mediastínicos aumentados de tamaño. Osteopenia difusa de aspecto moteado. Dudosa lesión lítica en cuerpo vertebral de T9 sin compromiso evidente de la cortical.
Impresión diagnóstica: Nódulos pulmonares sólidos de naturaleza indeterminada. Ateromatosis aorto-coronaria. Dudosa lesión litica del cuerpo vertebral de T9